INFORME DE TC DE TÓRAX

DESCRIPCIÓN DE HALLAZGOS:
Adecuado contraste de la arteria pulmonar y sus ramas. Defecto de llenado central en rama segmentarias apical para el lóbulo superior derecho compatible con trombo. El tronco arterial pulmonar de calibre normal. Corazón de tamaño normal. Calcificaciones del anillo mitral. No se observa derrame pericárdico. Aorta torácica permeable y de calibre normal. Troncos supraaórticos elongados. No se observaron adenopatías. Derrame pleural bilateral leve. Ascenso de la cúpula frénica derecha. Vía aérea principal permeable. Atelectasias en banda de lóbulos inferiores y atelectasia parcial del lóbulo medio. Cambios de aspecto actínico en el lóbulo superior izquierdo y segmento superior del lóbulo inferior izquierdo. No se observa condensaciones. Opacidades en vidrio esmerilado peribroncovasculares en el segmento anterior del lóbulo superior derecho, inespecíficas. Sin lesiones óseas de carácter agresivo. Signos de mastectomía izquierda.

IMPRESIÓN:
Tromboembolismo pulmonar segmentario apical derecho de aspecto agudo, sin signos de sobrecarga ventricular derecha. Leve derrame pleural bilateral. Atelectasias bilaterales.